TC DE TÓRAX
ANTECEDENTES CLÍNICOS: Tromboembolismo pulmonar. Aneurisma de aorta abdominal.
DESCRIPCIÓN DE HALLAZGOS: Se obtiene adecuada opacificación de la arteria pulmonar y sus ramas principales, no identificando defectos de llene sugerentes de tromboembolismo pulmonar. Corazón de tamaño normal, con adecuada relación de las cámaras ventriculares (VD / VI menor de 1). Leve calcificación valvular aórtica. Extensas calcificaciones en vasos coronarios. Tronco de la arteria pulmonar de calibre normal, mide 26 mm. Pericardio fino, sin derrame. Superficies pleurales sin alteraciones. Aorta torácica de calibre normal, con diámetros máximos de 39 mm en aorta ascendente y 30mm en el arco. Aorta descendente proximal y en tercio medio de 29 mm y a nivel de la unión toracoabdominal de 27 mm. Leve calcificación parietal en el arco y placas ateromatosas mixtas en aorta descendente, estas últimas predominantemente hipodensas con algunas de superficie irregular. Troncos supraaórticos con algunas calcificaciones parietales. Origen conjunto de la carótida común izquierda y del tronco braquiocefálico derecho como variante. Vía aérea central principal permeable. Engrosamiento difuso de los bronquios. Leve enfisema paraseptal y centroacinar con algunos quistes enfisematosos de hasta 13 mm. No se observan focos de condensación. Escasos nódulos de hasta 2 mm inespecíficos, p.ej. en segmento apicoposterior de lóbulo superior izquierdo (imagen 155), segmento superior del lóbulo inferior derecho (imagen 185), segmento basal posterior del lóbulo inferior derecho (imagen 223). Dos opacidades nodulares subpleurales de hasta 4 mm en el lóbulo medio y otra en la língula inferior, de morfología triangular o aplanada, que pueden corresponder a linfonodos intrapulmonares. Nódulo con patrón de calcificación benigna en lóbulo superior izquierdo. Finas bandas atelectásicas en lóbulo inferior izquierdo y língula. No identifico adenopatías mediastínicas ni axilares. Esqueleto torácico sin lesiones agresivas. Cambios degenerativos en columna dorsal. Pequeña hernia hiatal por deslizamiento.
IMPRESIÓN: Estudio sin evidencia de tromboembolismo pulmonar. Enfermedad ateromatosa de vasos coronarios. Ateromatosis aórtica y supraaórtica, con algunas placas de aspecto irregular en aorta descendente. Leve enfisema pulmonar. Pequeños nódulos pulmonares, inespecíficos. Pequeña hernia hiatal.